TOMOGRAFÍA COMPUTADA DE TÓRAX
HALLAZGOS: Árbol traqueo-bronquial principal permeable. Pulmones adecuadamente insuflados, sin imágenes de condensación ni nódulos. En el ápice pulmonar derecho se observan dos imágenes quisticas de 8 y 11 mm. No se observa pneumotorax. Superficies pleurales y pericardio sin alteraciones. Extenso pneumomediastino, que compromete la zonas peritraqueales y bronquiales, periesofágicas y perivasculares. Se extiende hacia craneal hasta las zonas supraclaviculares y hacia el canal raquídeo. Corazón de tamaño normal. Grandes vasos mediastínicos de trayecto y calibre normales. No se observan linfonodos mediastínicos aumentados de tamaño. Esqueleto torácico sin lesiones traumáticas ni infiltrativas evidentes.
IMPRESIÓN DIAGNÓSTICA: Extenso pneumomediastino., aire en el canal raquideo.y en el tejido celular subcutaneo cervical y de la pared torácica izquierda. No se logra establecer el origen del pneumomediastino.